Informe de TC de tórax

Hallazgos:
Vía aérea principal permeable. Engrosamiento bilateral de las paredes bronquiales. No se observa focos de condensación ni nódulos sospechosos. Enfisema pulmonar de predominio paraseptal bilateral leve. Tenue patrón de atenuación en mosaico pulmonar bilateral, sin cambios. No se observa derrame pleural. Corazón de tamaño normal. No se observa derrame pericárdico. Aorta y arteria pulmonar de trayecto y calibre conservados. Placas de ateroma calcificadas parietales en aorta descendente. Linfonodos mediastínicos e hiliares sin cambios significativos, el mayor mide 10 mm de eje menor en el hilio derecho. Secuelas de fracturas costales derechas.

Impresión diagnóstica:
Control de cáncer de próstata, sin variaciones significativas.